TOMOGRAFÍA COMPUTADA DE TÓRAX

DESCRIPCIÓN DE HALLAZGOS:
Tráquea y bronquios principales permeables. Atelectasias subsegmentarias de los lóbulos inferiores. No se observan focos de condensación ni nódulos pulmonares sospechosos. Superficies pleurales sin alteraciones. Corazón de tamaño normal. Calcificaciones coronarias. Pericardio fino. Grandes vasos mediastínicos de trayecto y calibre normal. Placas de ateroma calcificadas y no calcificadas de la aorta. No se observa linfonodos aumentados de tamaño. Esqueleto tóracico sin lesiones destructivas. Fracturas costales derechas (3ª a 6ª) consolidadas. Cambios degenerativos de la columna dorsal, destacando osteofito no marginal posterior T12-L1.

IMPRESIÓN:
Ateromatosis aortocoronaria.